Tomografía computada de tórax
Descripción de hallazgos: Enfisema centrolobulillar y paraseptal mayor en las regiones superiores de ambos pulmones. En el segmento lingular del lóbulo superior izquierdo se visualiza un nódulo de 4 mm. de diámetro, no calcificado. No se observan otros nódulos. Superficies pleurales normales. Grandes vasos de configuración y calibre normal. Ateromatosis aórtica. Corazón de tamaño normal. Linfonodo aumentado de tamaño en la ventana aorto pulmonar mide 11 mm. de diámetro menor.
Impresión: Enfisema pulmonar. Pequeño nódulo en el lóbulo superior izquierdo, de aspecto tomográfico indeterminado. Linfonodo mediastínico aislado aumentado de tamaño. Ateromatosis aórtica.